Hallazgos: Examen técnicamente limitado por marcado artefacto de movimiento respiratorio. Adecuado contraste del tronco de la arteria pulmonar. No se identifica defectos de llene endoluminales sugerentes de trombos en las ramas principales. El tronco de la arteria pulmonar mide hasta 34 mm. Corazón de tamaño normal, con relación VD/VI < 1. Resto de grandes vasos mediastínicos de calibre y trayecto normales. Placas calcificadas de aorta y troncos supraaórticos. Leve derrame pleural bilateral mayor a derecha. Pericardio sin alteraciones. Árbol traqueo-bronquial principal permeable. Han aparecido focos de vidrio esmerilado en lóbulos superiores, de predominio periférico, de distribución parcheada. No se observa condensaciones. No se observa linfonodos mediastínicos aumentados de tamaño. No se identifica lesiones óseas de aspecto agresivo. Fracturas antiguas costales izquierdas. Catéter central derecho con extremo distal en vena cava superior. Aumento de la densidad de los tejidos blandos de la pared toracoabdominal derecha.
Impresión: Estudio sin evidencias de tromboembolismo pulmonar. Focos de vidrio esmerilado bilateral, que puede ser de origen inflamatorio. Aumento de calibre del tronco de la arteria pulmonar. Leve derrame pleural bilateral mayor a derecha. Ateromatosis de aorta y troncos supraaórticos.